Antecedentes clínicos: Cáncer testicular operado más radioterapia el 2009. Seguimiento.
Hallazgos: Vía aérea principal permeable. No se observan imágenes de condensación ni nódulos de aspecto sospechoso. Pequeños nódulos parcialmente calcificados de hasta 4 mm, a modo ejemplo en el segmento basal lateral del lóbulo inferior izquierdo (Imagen 221) y en el segmento basal posterior del lóbulo inferior izquierdo (imagen 194), benignos. Corazón de tamaño normal. Pericardio fino, sin derrame. Superficies pleurales sin alteraciones. Grandes vasos mediastínicos de calibre y trayecto normal. Tronco de la arteria pulmonar mide 22 mm de diámetro. No se observan linfonodos mediastínicos aumentados de tamaño. Esqueleto torácico sin lesiones agresivas. Leves cambios degenerativos en columna dorsal.
Impresión: Estudio sin evidencia de diseminación de primario conocido.